Tomografía computada de tórax
Hallazgos: Árbol traqueobronquial principal permeable. Pulmones adecuadamente insuflados, sin imágenes de condensación. Se aprecia pequeño nódulo calcificado de 3 mm en el segmento basal anteromedial izquierdo. No se observan nódulos sospechosos. Se observa placa de engrosamiento pleural con calcificaciones en el aspecto basal anterolateral izquierdo de la pleura, que actualmente mide 4,2 cm de diámetro mayor. Pericardio sin alteraciones. Corazón levemente aumentado de tamaño, con calcificaciones de las arterias coronarias. Grandes vasos mediastínicos de calibre y trayecto conservados. Se observan calcificaciones parietales aorticas. Lesion ovalada con densidad liquida y sin realce, supradiafragmatica anterior paramediana derecha, que mide 25 mm de diámetro mayor (se compara con TC abdomen del 2008 en el cual media 21 mm). Esqueleto toracico sin lesiones destructivas. Múltiples cambios degenerativos a nivel de la columna dorsal.
Impresión: Placa de engrosamiento pleural izquierda, de aspecto residual. Ateromatosis aortica y de las arterias coronarias. Lesion paracardiaca supradiafragmatica derecha, podría corresponder a quiste pericardico.